Tomografía computada de tórax
Hallazgos: Lobectomía inferior izquierda. Vía aéra principal permeable. No se observa imágenes de condensación. Nódulos pulmonares y opacidades nodulares bilaterales, algunos de ellos subpleurales, la mayor de 10 mm en el segmento lingular, que no han variado de tamaño respecto a examen previo. Derrame pleural laminar izquierdo, probablemente residual. No se observa derrame pleural a derecha. No se observa neumotórax. Grandes vasos mediastínicos de calibre normal. Corazón de tamaño normal. Linfonodos mediastínicos de tamaño normal.
Impresión: Nódulos pulmonares bilaterales de naturaleza indeterminada, estables en tamaño. Resto del examen sin variaciones.